Hallazgos:
Tubo traqueal bien posicionado. Tráquea y bronquios principales permeables. Pulmones poco insuflados, atelectasia pasiva parcial del segmento basal en ambos lóbulos inferiores. Cicatriz periférica con material de sutura en el lóbulo superior derecho. Derrame pleural izquierdo de leve cuantía. No observo neumotórax ni neumomediastino. Placa pleural calcificada de aspecto residual en el hemitórax derecho. Silueta cardíaca aumentada de tamaño, cicatriz adelgazada antero septal y apical del VI. Calcificación coronaria. Sonda enteral por esófago torácico con extremo distal a nivel gástrico. Catéter de hemodiálisis yugular izquierdo con extremo en vena cava superior. Vía venosa yugular derecha con extremo en vena cava superior.

Impresión:
Cicatrices parenquimatosas pulmonar derecha, placa pleural calcificada aspecto residual en la cavidad pleural derecha. Derrame pleural izquierdo de leve cuantía. Atelectasia parcial de lóbulos inferiores. Ateromatosis cálcica de arterias coronarias. Cicatriz de infarto en territorio de la DA.